Informe de TC de tórax

Hallazgos:
Árbol tráqueo-bronquial principal permeable. Discreta dilatación de estructuras bronquiales en los lóbulos inferiores, con sus paredes engrosadas. Pulmones bien insuflados, sin sombras de condensación ni nódulos. Finas imágenes lineales de aspecto cicatricial en los lóbulos inferiores. Grandes vasos mediastínicos de trayecto y calibre normal. No se observa derrame pleural. No se observa linfonodos mediastínicos aumentados de tamaño. Corazón de tamaño normal.

Impresión:
Bronquiectasias cilindricas en los lobulos inferiores. No se observa signos sugerentes de infección TBC.